INFORME DE TC DE TÓRAX

DESCRIPCIÓN DE HALLAZGOS:
Línea venosa yugular derecha con extremo distal insinuándose en aurícula derecha. Sonda enteral por esófago torácico con extremo distal dirigido al abdomen. Canula de traqueostomía bien posicionada. Árbol traqueobronquial muestra permeabilidad de la tráquea, con oclusión del bronquio principal izquierdo determinado por material hipodenso, asociado a una imagen de leve mayor densidad y forma convexa, a distal hay extensa condensación lobar inferior, que muestra algunas bronquiectasias y broncograma mucoso, opacidades en arbol en brote del lobulo superior, y disminución global de volumen del campo izquierdo. Persiste imagen ovalada, hipodensa a distal en el segmento basal lateral del lóbulo inferior derecho, de menor diámetro en comparación a TC previo y que en este contexto podría corresponder a una bronquiectasia quística con impactación mucosa. Bronquiectasias cilíndricas de segmentos basales de lóbulo inferior derecho. Tenues opacidades en "vidrio esmerilado" en ambos lóbulos superiores sin cambios respecto a examen previo. Grandes vasos mediastínicos de calibre y trayecto normal. Corazón de tamaño normal. Derrame pleural izquierdo de moderada cuantía sin realce pleural ni cambios respecto a examen previo.

IMPRESIÓN:
Oclusión de bronquio interlobar izquierdo, con condensación post obstructiva lobar asociada, sin cambios respecto a examen previo. Hay una imagen convexa que plantea lesión endobronquial. Bronquiectasias y signos de impactación mucosa del LID. Derrame izquierdo sin cambios. No se identifican nuevos focos de condensación